TC de tórax

Hallazgos:
Vía aérea presentan permeables. Patrón reticular y vidrio esmerilado periférico asociado a bronquiectasias y bronquioloectasias por tracción , de predominio en lóbulos inferiores, con marcada disminución de volumen de éstos. Además se observa condensaciones periféricas anterolaterales en los lóbulos superiores asociadas a bronquiolectasias por tracción. Estos hallazgos han permanecido estables. No se observa panalización. Calcificaciones puntiformes periféricas pulmonares bilaterales. Nódulo sólido adyacente a la cisura menor de 7 mm, sin cambios respecto a estudio previo, puede corresponder a un linfonodo intrapulmonar. No se observa derrame pleural. Corazón de tamaño normal. No se observa derrame pericárdico. Grandes vasos mediastínicos de trayecto y calibre normal. Pequeñas calcificaciones aórticas y del origen de la arteria subclavia izquierda. No se observa linfonodos aumentados de tamaño. Esqueleto torácico sin lesiones traumáticas ni destructivas. Cambios degenerativos de la columna dorsal. Nódulo tiroideo derecho de aproximadamente 25 mm. Lesiones hepáticas hipodensas de los lóbulos derecho y caudado, de hasta 49 mm, de mayor tamaño que en estudio previo. Pequeña hernia hiatal.

Impresión:
Enfermedad pulmonar fibrosante con patrón de neumonía intersticial no específica (NSIP), estable. Ateromatosis aórtica. Nódulo tiroideo derecho. Hernia hiatal. Aumento de tamaño de las lesiones focales hepáticas.